Hallazgos:
Tráquea y bronquios fuentes permeables. Imagen nodular endoluminal de aproximadamente 3 mm en el bronquio para el lóbulo medio, que se desplaza levemente hacia proximal posterior a la tos, posiblemente corresponda a secreciones. No se observa focos de condensación. Dos nódulos pulmonares sólidos en el segmento apicoposterior del lóbulo superior izquierdo, de contornos mal definidos, uno lateral con leve broncograma aéreo de 7 mm sin variaciones y otro anterior de aproximadamente 9 mm, de mayor tamaño que en examen previo (5 mm). Otras imágenes nodulares pulmonares bilaterales más pequeñas, la mayor de 5 mm en el segmento basal lateral del lóbulo inferior izquierdo. Imágenes quísticas pulmonares izquierdas, la mayor de 16 mm en la língula. Tronco de la arteria pulmonar y aorta torácica de calibre normal, con algunas placas de ateromas parietales aórticas y en troncos supraaórticos. Cámaras cardiacas de tamaño conservado. Linfonodos mediastínicos de tamaño normal. No hay representación de las venas yugular interna, subclavia ni innominada a izquierda. Reservorio en pared torácica anterior izquierda con catéter con extremo en zona de vena innominada izquierda. Áreas de esclerosis mal delimitadas en el aspecto anterior de los cuerpos vertebrales T12 y L1, inespecíficas.

Impresión:
Nódulos pulmonares bilaterales de naturaleza indeterminada, uno de ellos de mayor tamaño que en examen previo, sugerentes de implantes secundarios. Ateromatosis cálcica aórtica y de troncos supraaórticos. Signos de trombosis venosa crónica yugular interna, subclavia e innominada a izquierda.